TC de tórax
Hallazgos: Árbol traqueo bronquial principal permeable. Parénquima pulmonar sin imágenes de condensación. Pequeño nódulo sólido de 5 mm ubicado en el segmento lateral del lóbulo medio (Im 77). Nódulo de 4 mm endobronquial en el LID (Im 96) Algunas bandas atelectásicas en el lóbulo medio y lóbulo inferior derecho. Opacidades lineales en los segmentos posteriores bilaterales, en probable contexto de hipoinsuflación. Quiste pulmonar de 9 mm en el segmento superior del lóbulo inferior derecho, con contenido aéreo. Corazón de tamaño normal. No se observa derrame pericárdico. Grandes vasos mediastínicos de trayecto y calibre normales. Ateromatosis calcificada de callado y aorta descendente y sus ramas coronarias. Linfonodo periesofágico de 9 mm. Adenopatía retrocrural de 9 mm. No se observa derrame pleural. Esqueleto torácico sin lesiones destructivas.
Impresión: Pequeños nódulos pulmonares derechos de naturaleza indeterminada. Adenopatía retrocrural y periesofágica. Ateromatosis aortocoronaria.